Tomografía computada de tórax
Hallazgos: Árbol traqueo-bronquial principal permeable. Ascenso del hemidiafragma izquierdo. Pulmones sin imágenes de condensación. Material de sutura en el segmento anterior del lóbulo superior izquierdo. Foco de vidrio esmerilado peribroncovascular en el segmento superior del lóbulo inferior derecho. Persisten los nódulos sólidos de hasta 5 mm en el segmento superior del lóbulo inferior izquierdo. Pequeña hernia de parénquima pulmonar posterolateral de 9 mm en el 9º espacio intercostal izquierdo. No se observa derrame pleural ni neumotórax. Superficie pleural lisa. Corazón de tamaño normal. Pericardio sin alteraciones. Tronco de la arteria pulmonar mide 30 mm, sin cambios. Linfonodos mediastínicos de tamaño normal. Esqueleto torácico sin lesiones óseas traumáticas ni destructivas.
Impresión diagnóstica: Pequeño foco de vidrio esmerilado en el lóbulo inferior derecho, inespecífico, puede estar en contexto inflamatorio. Estabilidad en tamaño de los nódulos pulmonares izquierdos. Pequeña hernia pulmonar en el lóbulo inferior izquierdo.